Hallazgos:
Aorta de configuración normal y pared fina, sin evidencia de hematoma parietal ni disección. Las medidas de la aorta son las siguientes: Medidas (mm) Anillo valvular 27 Porción sinusal 32 Unión sinotubular 24 Aorta ascendente 25 Cayado 24 Istmo 23 Aorta descendente prox. 21 Aorta supradiafragmática 20 Arteria pulñmonar principal de 26 mm. Corazón de tamaño normal. Pericardio sin alteración. Traquea y bronquios permeables y de calibre conservado. Discreta condensación subpleural posterior bilateral Linfonodos mediastínicos sin alteraciones. Discreto derrame pleural derecho

Impresión diagnóstica:
· Sin hallazgos de enfermedad aortica. · Discreto derrame derecho y leve condensación subpleural basal bilateral.